Informe de TC de tórax

Hallazgos:
Tráquea permeable. Pulmón derecho disminuido de volumen, con signos de lobectomía parcial superior derecha. La masa sólida infiltrativa con extensión al mediastino y región hiliar derecha y remanente pulmonar del lóbulo superior ha aumentado de tamaño, mide aproximadamente 56 x 65 mm en sus diámetros mayores en el plano axial. Persiste la disminución de calibre del bronquio fuente derecho de similar cuantía, con aumento del compromiso sobre el bronquio remanente del lóbulo superior. Ha aparecido engrosamiento septal en el pulmón derecho. Persisten algunos nódulos en el pulmón izquierdo de hasta 5 mm. Extenso derrame pleural derecho, con contornos convexos. Aorta torácica de calibre conservado. No se observa un plano de clivaje entre las estructuras venosas del mediastino superior y la masa previamente descrita. Corazón de tamaño conservado. Ha aparecido leve derrame pericárdico. Algunos linfonodos mediastínicos aumentados de tamaño.

Impresión diagnóstica:
Masa neoplásica infiltrativa pulmonar derecha con un compromiso mediastínico e hiliar de mayor tamaño que en estudio previo. Nódulos pulmonares izquierdos compatibles con implantes secundarios. Derrame pleural severo derecho con signos de loculación. Derrame pericárdico leve de reciente aparición. Engrosamiento septal pulmonar derecho, que puede corresponder a edema intersticial o a linfangitis carcinomatosa.